DESCRIPCIÓN DE HALLAZGOS:
Arbol traqueo bronquial principal permeable Pulmones adecuadamente insuflados, sin imágenes de condensación. Se observan al menos tres nódulos calcificados entre 2 y 4 mm en el pulmón izquierdo. Leve enfisema centrilobulillar y septal de ambos lóbulos superiores. Superficies pleurales y pericardio sin alteraciones. Corazón de tamaño normal. Placas ateromatosas calcificadas de la arteria coronaria izquierda. Grandes vasos mediastínicos de trayecto y calibre normal. El tronco de la arteria pulmonar mide 22 mm, la aorta ascendente 28 mm y la aorta descendente 22 mm. Algunas calcificaciones en el arco aórtico. No se observan linfonodos mediastínicos aumentados de tamaño. Esqueleto torácico sin lesiones.

IMPRESIÓN:
Nódulos pulmonares calcificados de aspecto benigno. Enfisema centrilobulillar y septal. Placas ateromatosas calcificadas en el arco aórtico y coronaria izquierda.